Informe de TC de tórax
Hallazgos: Arbol traqueobronquial principal permeable. Leve engrosamiento bronquial y de las cisuras. Grandes vasos mediastínicos de calibre y trayecto conservado. No se observan focos de condensación ni nódulos sospechosos. Bandas atelectásicas basales. Leve derrame pleural derecho, sin signos de tabicación. Corazón aumentado de tamaño Linfonodo para-aórtico prominente, Placas de ateroma calcificadas aorticas , en tronco arterial braquiocefalico y coronarias. No se identifican lesiones óseas torácicas traumaticas o destructivas
Impresión diagnóstica: Cardiomegalia Algunos signos de edema intersticial. Leve derrame pleural derecho. Ateromatosis aórtica y coronaria,